Tomografía computada de tórax
Hallazgos: Examen con artefactos de movimiento. Arteria pulmonar de calibre conservado, permeable así como sus ramas principales. No se identifican defectos de llene endoluminales. Corazón aumentado de tamaño. Vasos supraaórticos de configuración habitual. Aorta torácica de calibre normal, con múltiples placas de ateroma calcificadas. Adenopatías mediastínicas, la mayor de ellas adyacente al cayado aórtico, de 2.7 x 1.5 cm. de diámetro. Pulmones se observan hipoinsuflados, con la presencia de imagen en vidrio esmerilado bilateral de predominio central y engrosamiento peribroncovascular central bilateral, principalmente. También se observan algunos septos engrosados, principalmente hacia las bases, en donde se advierten algunas tenues imágenes nodulares mayores a izquierda. Dos pequeños nódulos pulmonares en el lóbulo superior derecho y otro en el lóbulo inferior izquierdo, de 3 mm de diámetro. Moderada cantidad de derrame pleural bilateral. En ventana ósea no se identifican imágenes sugerentes de implantes secundarios.
Impresión: Examen negativo para TEP. Hallazgos compatibles con edema pulmonar agudo, asociado a derrame pleural bilateral. Adenopatías mediastínicas de aspecto metastásico. Pequeños nódulos pulmonares de aspecto indeterminado. Ateromatosis aórtica.